TC de tórax
Hallazgos: Árbol traqueo-bronquial principal permeable. Engrosamiento bronquial difuso. Se han resuelto algunos de los focos de vidrio esmerilado y las imágenes condensación peribroncovasculares, persistendo las bandas parenquimatosas retractiles asociadas a bronquiectasias cilíndricas. Estos cambios predominan en lóbulos inferiores, lóbulo medio y en menor medida en la língula y no han variado significativamente en extensión. Se agregado un nódulo peribronquial de 7 mm en segmento apicoposterior de lóbulo superior izquierdo. Tronco de la arteria pulmonar de 25 mm. Cámaras cardiacas de tamaño conservado. Extensas calcificaciones coronarias y algunas también en el plano valvular aórtico. Pericardio sin alteraciones. Algunas placas calcificadas en el arco aórtico y la aorta descendente y en troncos supraaórticos. La arteria vertebral izquierda nace desde el arco aórtico, con una placa calcificada en su origen. No se observa linfonodos mediastínicos aumentados de tamaño. Derrame pleural laminar bilateral. Fracturas costales antiguas anteriores bilaterales sin cambios. Fractura con acuñamiento de los cuerpos vertebrales de T7, T10, T12, L1 y L2. La lesión en T10 no estaba presente en estudio previo. Aumento del tamaño tiroideo.
Impresión: Control de enfermedad pulmonar difusa conocida con extensas bandas parenquimatosas retractiles y bronquiectasias que se mantienen de similar extensión respecto a estudio previo. Nódulo pulmonar en lóbulo superior izquierdo, indeterminado. Líquido pleural laminar bilateral. Ateromatosis aórtica, coronaria y de vasos supraaórticos. Múltiples fracturas con aplastamiento de cuerpos vertebrales, agregándose T10. Bocio.